TC de tórax

Hallazgos:
Vía aérea principal permeable. No se observa focos de condensación ni nódulos pulmonares sospechosos. No se observa derrame pleural. Superficies pleurales lisas. Grandes vasos mediastínicos de trayecto y calibre conservados. Corazón de tamaño normal. Linfonodos mediastínicos de tamaño normal. Esqueleto torácico sin lesiones destructivas.

Impresión diagnóstica:
Examen sin hallazgos patológicos.